Descripción de hallazgos:
Traquea y bronquios principales permeables y de calibre normal. Moderado enfisema pulmonar, más destacado en las regiones medias y superiores de ambos pulmones, de predominio centrolobulillar. No se observan nódulos, focos de condensación ni signos de compromiso intersticial. Opacidades lineales e aspecto residual en ambas bases pulmonares. Grandes vasos de configuración y calibre normal. Ateromatosis aórtica y de arterias coronarias. Corazón levemente aumentado de tamaño a expensas del ventrículo izquierdo. No se observa linfonodos hiliares o mediastínicos aumentados de tamaño.

Impresión diagnóstica:
Examen sin hallazgos sugerentes de diseminación secundaria intratorácica. Enfisema pulmonar. Ateromatosis aórtica y de arterias coronarias.